Tomografía computada de tórax
Hallazgos: Signos de lobectomía total del LID. El resto del árbol tráqueo-bronquial principal y los grandes vasos mediastínicos son de trayecto y calibre habituales. Opacidades lineales irregulares, parcheadas, bilaterales de predominio periférico, principalmente en los segmentos apical y anterior del LSD, língula y en ambas bases, que tiende a respetar el parénquima en los recesos costo-diafragmáticos posteriores, asociadas a algunas bronquioloectasias por tracción y tenues opacidades en vidrio esmerilado. No se identifican focos de condensación ni nódulos pulmonares sospechosos. No se observan adenopatías mediastínicas. No se identifica derrame pleural ni pericárdico. Corazón de tamaño normal. Cambios post quirúrgicos en la pared lateral del hemitórax derecho adyacentes al quinto arco costal Ateromatosis calcificada aórtica y en el origen del tronco arterial braquicefálico. Signos de esteatosis hepática difusa.
Impresión: Lobectomía inferior derecha. Signos de enfermedad pulmonar intersticial inicial con algunos elementos de fibrosis. Pequeña hernia hiatal por deslizamiento